Informe de TC de tórax

Hallazgos:
Arbol tráqueo bronquial principal permeable. Persiste leve engrosamiento de las paredes bronquiales en forma bilateral. No se observan imágenes de condensación. Se observa disminución de tamaño y densidad del nódulo de contorno espiculado en el segmento posterior del lóbulo superior derecho descrito en exámenes previos, el que actualmente mide 8 mm de diámetro. El resto de los nódulos pulmonares descritos en exámenes anteriores tampoco muestran progresión. No han aparecido nuevos nódulos. Persiste enfisema paraseptal y centro lobulillar bilateral de predominio en los lóbulos superiores. Bandas atelectásicas en lóbulo medio, língula y lóbulos inferiores, sin cambios. No se observa derrame pleural ni neumotórax. Persiste imagen nodular pleural a nivel del segmento superior del lóbulo inferior izquierdo, sin variaciones. Grandes vasos mediastínicos de trayecto y calibre normales. Numerosas placas ateromatosas calcificadas y algunas hipodensas irregulares principalmente en arco aórtico y aorta descendente. Corazón de tamaño normal. Calcificaciones de arterias coronarias. No se observa linfonodos mediastínicos aumentados de tamaño. Hernias diafragmáticas posteriores bilaterales con contenido adiposo. Fracturas costales bilaterales de aspecto antiguo, sin cambios.

Impresión:
Nódulos pulmonares bilaterales, que han disminuido de densidad y tamaño respecto a examen previo. Enfisema pulmonar estable. El resto del examen no presenta cambios significativos.